Hallazgos:
Tráquea y bronquios principales permeables. Densidades irregulares periféricas en el vértice de ambos lóbulos superiores de aspecto residual. Nódulo sólido de 4 mm de diámetro en el segmento superior del LID (imagen 91). Grandes vasos mediastínicos de trayecto y calibre normales. No se observa linfonodos mediastínicos aumentados de tamaño. Cámaras cardíacas de tamaño normal. Pericardio fino. No se observa derrame pleural.

Impresión:
Pequeño nódulo sólido de naturaleza determinada en uréter derecho. Lesiones de aspecto residual en el vértice de ambos lóbulos superiores.